Informe de TC de tórax
Descripción de hallazgos: Arbol traqueobronquial principal permeable. Opacidades en vidrio esmerilado en los segmentos basales de ambos campos pulmonares inespecíficas. No se observan focos de condensación ni nódulos. Superficies pleurales y pericardio sin alteraciones. Corazón de tamaño levemente aumentado. Grandes vasos mediastínicos de trayecto y calibre normales. La aorta ascendente mide 31 mm y la descendente 25 mm. El tronco de la arteria pulmonar mide 30 mm. Linfonodos mediastínicos levemente aumentados de tamaño. Esqueleto torácico sin alteraciones.
Impresión: Opacidades en vidrio esmerilado bibasales inespecíficas, posiblemente de origen inflamatorio.